Tomografía computada de tórax
Hallazgos: Tráquea y bronquios permeables y de calibre conservado. Leve engrosamiento bronquial en las regiones centrales de ambos pulmones. Leve derrame pleural bilateral mayor a derecha. Leve condensación subpleural asociada el derrame. En el parénquima pulmonar se observan algunas opacidades tenues en vidrio esmerilado y en la regiones apicales focos de mayor densidad de distribución peribronquial y periférica no específica. En algunas zonas se asocia a un patrón reticular periférico algo más evidente en la base derecha y ápice izquierdo No se observa engrosamiento de septos interlobulillares u otros signos de edema cardiogénico actual. Granulomas calcificados bilaterales Aorta de calibre normal. Dilatación del tronco de la arteria pulmonar, mide 3.6 cm. Ateromatosis aórtica y de arterias coronarias. Stent en descendente anterior y circunfleja. Linfonodos mediastínicos paratraqueales aumentados de tamaño, el mayor de ellos de 2.4 cm. Corazón levemente aumentado de tamaño. Fracturas costales izquierdas consolidadas.
Impresión diagnóstica: Opacidades pulmonares visibles sin atributos de especificidad. Puede corresponder a una enfermedad intersticial como NSIP, manifestación residual de una neumonia organizada o enfermedad secundaria a fármacos. Menos probable una infección por germen no habitual (viral) sobreagregado. Adenopatías mediastínicas. Corazón aumentado de tamaño. Signos de hipertensión pulmonar Derrame pleural bilateral mayor a derecha. Ateromatosis aórtica y de arterias coronarias.